TOMOGRAFÍA COMPUTADA DE TÓRAX

DESCRIPCIÓN DE HALLAZGOS:
Arteria pulmonar adecuadamente opacificada, de calibre normal, sin defectos de llene en su tronco ni en sus principales ramas. Relación ventrículo derecho/ventrículo izquierdo menor a uno. Traquea y bronquios principales permeables. Campos pulmonares bien expandidos. No hay condensaciones ni masas. No se observa derrame pleural. Corazón de tamaño normal. No hay derrame pericardio.

IMPRESIÓN:
Examen negativo para TEP.